TC de tórax
Hallazgos: Arbol traqueo bronquial principal permeable. Pequeño traqueocele. No se observan focos de condensación. Bandas atelectásicas bibasales y fenómenos hipoventilatorios. Linfonodos mediastínicos de tamaño conservado. Corazón de tamaño conservado. Grandes vasos mediastínicos permeables, de calibre conservado.
Impresión diagnóstica: Bandas atelectásicas bibasales Resto del examen sin hallazgos patológicos.